TOMOGRAFÍA COMPUTADA DE TÓRAX

DESCRIPCIÓN DE HALLAZGOS:
Árbol tráqueo-bronquial principal permeable. Grandes vasos mediastínicos de trayecto y calibre normal. Pulmones bien insuflados, sin imágenes de condensación ni nódulos. No se observa derrame pleural. No se observa linfonodos mediastínicos aumentados de tamaño. Corazón de tamaño normal. Engrosamiento de la piel en la región pre-esternal de hasta 6 mm y cercano al pliegue inframamario izquierdo. Aumento de densidad del tejido adiposo de la hipodermis a la altura del cuerpo esternal. No se observan alteraciones óseas, en los planos musculares adyacentes o colecciones profundas.

IMPRESIÓN DIAGNÓSTICA:
Cambios inflamatorios pre-esternales e inframamario izquierdo superficiales.